Descripción de hallazgos: Traquea y bronquios principales permeables. Defectos de llene en arteria pulmonar derecha principal con extensión a ramas del lóbulo inferior derecho. Ademas hay defectos de llene en ramas basales y lingular del lóbulo inferior izquierdo. Campos pulmonares bien expandidos . Opacidades en segmentos basales de ambos lóbulos inferiores que pueden corresponder a áreas de hemorragia o infarto pulmonar. Nódulos pulmonares de 3 mm en segmento anterior del lóbulo superior derecho y de 7 mm en língula a izquierda. No se observa derrame pleural. Corazón de tamaño normal. No hay derrame pericardio . Proceso infiltrativo cuerpo dorsal bajo ya descrito en rm de columna.
Impresión diagnóstica: Tromboembolismo pulmonar de rama principal derecha y ramas segmentarias de lóbulos inferiores. Opacidades en segmentos basales de ambos lóbulos inferiores que pueden corresponder a áreas de hemorragia o infarto pulmonar. Nódulos pulmonares de aspecto inespecífico dado el contexto no se pueden descartar metástasis.